Informe de TC de tórax
Descripción de hallazgos: Se obtuvo adecuada representación del tronco y ramas de la arteria pulmonar, no observando defectos que sugieran trombos. Tronco de la arteria pulmonar de calibre normal. Corazón de tamaño conservado, sin dilatación del VD. No observo derrames pleural ni pericárdico. Adenopatías hiliares y mediastínicas que han disminuido de tamaño respecto a control previo. No se observa adenopatías axilares. Tráquea y bronquios principales permeables. Extenso patrón de relleno alveolar multifocal pulmonar, con mayor compromiso del lóbulo medio y língula, de aspecto sugerente de focos neumónicos, sin lesiones pulmonares cavitarias. Reservorio subcutáneo en pared torácica superior derecha con extremo distal del catéter en tronco venoso derecho.
Impresión diagnóstica: Estudio negativo para tromboembolismo pulmonar. Extenso patrón de relleno alveolar sugiere una neumonía multifocal. Adenopatías hiliares y mediastínicas, que pudieran corresponder a lesiones residuales de linfoma previo, sin poder descartar recidiva.